TC de tórax
Hallazgos: Traquea y bronquios permeables y de calibre. Signo de enfermedad pulmonar intersticial caracterizado por opacidades lineales e interfaces irregulares de predominio cortical, periférico asociado a aumento de densidad en vidrio esmerilado de estas mismas zonas y bronquiectasias por tracción. No se observa panalización. No hay focos de condensación. Nódulo de 4 mm. en el lóbulo superior derecho y 3 nódulos de 4 y 5 mm. en el lóbulo inferior izquierdo en la región basal. No se observa derrame pleural. Grandes vasos mediastínicos de trayecto y calibre conservado. Arterioesclerosis aórtica. Corazón de tamaño normal. Pericardio sin alteraciones. Linfonodos hiliares levemente aumentados de tamaño. Hernia hiatal por deslizamiento. Nódulo tiroideo derecho en la región inferior en relación al istmo de 16 mm. de diámetro, de estructura heterogénea con uso de contraste endovenoso. Adyacente a este nódulo se observa otra imagen nodular de 8 mm. en el lóbulo derecho. No se observan adenopatías cervicales. Enfermedad degenerativa de columna.
Impresión: Signos de enfermedad pulmonar intersticial con patrón de posible UIP. Pequeños nódulos pulmonares de naturaleza indeterminada. Arterioesclerosis aórtica. Nódulos tiroideos, que pueden corresponder a nódulos tiroideos verdaderos o adenomas paratiroideos, dado el antecedente clínico.